Informe de TC de tórax
Hallazgos: Vía aérea principal permeable y de calibre normal. No se observa focos de condensación ni nódulos pulmonares de aspecto sospechoso. Grandes vasos mediastínicos permeables y de calibre normal. Corazón de tamaño normal, no se observa derrame pericárdico. Pequeña hernia hiatal por deslizamiento. No se identificaron adenopatías mediastínicas, hiliares ni axilares. Sin lesiones óseas de carácter agresivo.
Impresión: Hernia hiatal.